TC DE TÓRAX
HALLAZGOS: Se logra adecuada opacificación de arteria pulmonar y ramas segmentarias. No se observan defectos de llene luminales sugerentes de trombo. Arteria pulmonar de calibre normal (20 mm) a nivel de la bifurcación. Cámaras cardiacas de tamaño normal, sin desviación septal y con relación VD/VI menor a 1. Grandes vasos mediastínicos de calibre normal. Placas de ateroma calcificadas aórticas. Árbol tráqueo-bronquial principal permeable. Pulmones regularmente insuflados, sin focos de condensación. No se observa derrame pleural ni neumotórax. No se observa linfonodos mediastínicos aumentados de tamaño, sin factor obstructivo evidente. Vía biliar dilatada, de hasta 13 mm a nivel del colédoco distal, sin factor obstructivo visible. Hernia hiatal por deslizamiento de pequeño tamaño.
IMPRESIÓN: Examen sin evidencias de tromboembolismo pulmonar. Dilatación moderada de la vía biliar, sin factor obstructivo visible. Pequeña hernia hiatal Ateromatosis calcica de la aorta.